DESCRIPCIÓN DE HALLAZGOS: Tubo endotraqueal a 5.8 cms de la carina Artrodesis cervical baja. Árbol tráqueo-bronquial principal permeable. Grandes vasos mediastínicos de trayecto y calibre normal. Focos de condensación bibasales, compatibles con atelectasias pasivas. Derrame pleural bilateral leve. Nódulos pulmonares calcificados de 2 mm, en los segmentos apical y apicoposterior de los lóbulos superiores derecho e izquierdo respectivamente. No se observa linfonodos mediastínicos aumentados de tamaño. Corazón de tamaño normal.
IMPRESIÓN: Derrame pleural bilateral leve. Nódulos pulmonares de características benignas.